Informe de TC de tórax
Hallazgos: Árbol traqueo-bronquial principal permeable. No se observan imágenes de condensación. Nódulo de 4mm en el segmento medial del lóbulo medio (imagen 247) Nódulo subpleural de 3 mm en el segmento posterior del lóbulo inferior izquierdo. (Imagen 231) Superficies pleurales y pericardio sin alteraciones. Corazón de tamaño normal. Aterosclerosis aórtica. Dilatación del cayado aórtico distal al nacimiento de la arteria subclavia izquierda con un diámetro de hasta 43 mm. La aorta ascendente de calibre normal, mide 37 mm y la aorta descendente 34 mm. En el territorio vascular pulmonar no se observan defectos de llene que sugieran trombos. Ganglios paratraqueales levemente aumentados de tamaño, de hasta por 12 mm. Esqueleto torácico sin lesiones traumáticas ni infiltrativas evidentes.
Impresión diagnóstica: Pequeños nódulos pulmonares inespecíficos Linfonodos mediastínicos levemente aumentados de tamaño. Dilatación del cayado aórtico.